TC de tórax

Hallazgos:
Vía aérea central permeable. No se observan focos de condensación. Tenue retículo subpleural en porciones declives y finas bandas atelectásicas de ambos lóbulos inferiores, de aspecto hipoventilatorio. Leve enfisema paraseptal y trazas de enfisema centroacinar, similar a estudio previo. Pequeñas opacidades nodulares en vidrio esmerilado en el segmento posterior del lóbulo superior derecho, de discreta mayor extensión respecto a estudio previo, asociado a leve engrosamiento y dilatación de los bronquios adyacentes. No se observan nódulos de carácter sospechoso. Superficies pleurales y pericardio sin alteraciones. Corazón de tamaño normal. Calcificaciones coronarias. Grandes vasos mediastínicos de trayecto y calibre normales. Placas de ateroma cálcico en troncos supraaórticos, arco aórtico y aorta descendente. Calcificacionesen la raíz aórtica. No se observa adenopatías mediastínicas. Pequeña hernia hiatal por deslizamiento. Calcificaciones gruesas de la mama izquierda. No se observa lesiones óseas infiltrativas en el esqueleto torácico. Aparente dilatación aneurismática de la porción visible de la aorta infrarrenal. Cálculo de 2 mm en el grupo caliciario superior del riñón izquierdo.

Impresión:
Pequeñas opacidades nodulares en vidrio esmerilado en el lóbulo superior derecho, algo mayores respecto a estudio previo, pudieran ser de origen inflamatorio. Leve enfisema pulmonar, estable. Ateromatosis aortocoronaria y de troncos supraaórticos. Calcificaciones mamarias izquierdas, de aspecto cicatricial. Pequeña hernia por deslizamiento. Aneurisma de la aorta infrarrenal. Nefrolitiasis izquierda.